INFORME DE TC DE TÓRAX

HALLAZGOS:
Árbol traqueo-bronquial principal permeable. Pulmones sin imágenes de condensación ni nódulos sospechosos. Pequeño nódulo en vidrio esmerilado de 3 mm, con una calcificación puntiforme, en el segmento basal posterior del lóbulo inferior derecho (imagen 238) y nódulo calcificado de 2 mm en segmento medial del lóbulo medio (imagen 154), sin significado patológico. Superficies pleurales y pericardio sin alteraciones. Corazón de tamaño normal. Placas calcificadas en las coronarias y en el plano valvular aórtico. Grandes vasos mediastínicos de trayecto y calibre normales. Ateromatosis aórtica. No se observan linfonodos mediastínicos aumentados de tamaño. Esqueleto torácico sin lesiones traumáticas ni destructivas. Colecistolitiasis. Pequeña lesión focal hepática hipodensa de 8 mm en el segmento II, pudiera corresponder a quiste.

IMPRESIÓN:
Ateromatosis aórtica y coronaria. Colecistolitiasis.